INFORME DE TC DE TÓRAX
ANTECEDENTES CLÍNICOS: Obs neumonía.
DESCRIPCIÓN DE HALLAZGOS: Tubo traqueal bien situado. Tráquea y bronquios permeables. Derrame pleural bilateral leve en el lado derecho moderado en el lado izquierdo, sin signos de tabicación. Atelectasia en el lóbulo inferior izquierdo y banda atelectásicas en la base derecha. Engrosamiento de septos interlobulillares bilaterales de aumento atenuación en vidrio esmerilado con aspecto de edema intersticial. Focos de relleno alveolar de predominio en el lóbulo superior derecho, de distribución peribronquial y periférica. También se observan algunos focos en el lóbulo medio, inferior derecho y LSI. Aorta y arteria pulmonar de calibre conservado. Corazón de tamaño normal. Leve cantidad líquido pericárdico. Catéter venoso derecho en vena cava superior. Un catéter fino subclavio izquierdo se ubica en vena cava superior, presenta un trombo adherido y una imágen aérea en su región distal. Catéter grueso subclavio izquierdo con extremo distal en el tronco venoso braquiocefálico. Sonda enteral avanzada al abdomen. No se observan adenopatías hiliares o mediastínicas. Estructura ósea sin lesiones destructivas o infiltrativas.
IMPRESIÓN: Focos de condensación de predominio en el lóbulo superior derecho que pueden corresponder a un compromiso infeccioso. Derrame pleural bilateral mayor a izquierda. Atelectasia del lóbulo inferior izquierdo asociado al derrame. Signos de edema intersticial. Trombo adherido al extremo distal de una vía venosa subclavia izquierda.